Informe de TC de tórax

Descripción de hallazgos:
Vía aérea principal permeable. Opacidad en vidrio esmerilado en la periferia del lóbulo medio. No se observa nódulos pulmonares mayores a 5 mm. Leve derrame pleural bilateral. Leve engrosamiento septal liso en los lóbulos superiores. Tiroides con algunos nódulos hipodensos bilaterales. Grandes vasos mediastínicos permeables. Tronco de la arteria pulmonar de calibre conservado. Imágenes hipodensas lineales en las ramas principales de la arteria pulmonar, con extensión a ramas lobares. Calcificaciones parietales en aorta descendente. Corazón de tamaño normal, no se observa derrame pericárdico. No se identifica linfonodos mayores de 10 mm. Sin lesiones óseas de carácter agresivo. Catéter central derecho con extremo distal en vena cava superior.

Impresión:
Tromboembolismo pulmonar central bilateral de aspecto agudo, sin signos de sobrecarga ventricular derecha. Foco de vidrio esmerilado en el lóbulo medio, inespecífico. Leve derrame pleural bilateral. Algunos signos de edema pulmonar. Ateromatosis aórtica. Nódulos tiroideos.